TC de tórax
Hallazgos: Árbol tráqueo-bronquial principal permeable. Se observa disminución de tamaño de los nódulos pulmonares visualizados en examen previo. A modo de ejemplo, el nódulo situado en el segmento apical del LSD mide 3 mm (en examen previo medía 4 mm), el nódulo situado en el segmento basal anterior del LID mide 4 mm (en examen previo medía 5 mm) y el nódulo situado en el segmento basal posterior del LID mide 6 mm (en examen previo medía 7 mm). Atelectasia subsegmentaria en el lóbulo medio. No se observa derrame pleural. Corazón de tamaño normal. Calcificaciones valvulares aórticas. No se observa derrame pericárdico. Grandes vasos mediastínicos de trayecto y calibre normales. Ateromatosis cálcica aórtica. Reservorio de quimioterapia en región pectoral izquierda, con catéter subclavio izquierdo con su extremo insinuado en vena braquiocefálica izquierda. No hay representación de trayecto de las venas yugular , subclavia ni tronco braquicefalico a izquierda, probablemente por trombosis antigua. No se observa linfonodos mediastínicos aumentados de tamaño. Nódulo tiroideo izquierdo de 27 mm. Esqueleto torácico sin alteraciones significativas.
Impresión diagnóstica: Nódulos pulmonares de menor tamaño que en control previo. Nódulo tiroideo izquierdo. Ateromatosis calcica aórtica. Trombosis venosa braquicefalica izquierda antigua, con posición del extremo de catéter solo insinuado en tronco venoso.